Descripción de hallazgos: Aorta permeable, de calibre normal. No se observan imágenes sugerentes de disección, hematomas intramurales ni úlceras penetrantes. Ambas arterias bronquiales se originan de la aorta descendente inmediatamente distal al cayado, y presentan calibre conservado. Cámaras cardíacas de tamaño normal. No se observan linfonodos mediastínicos. Tráquea y bronquios principales permeables. Áreas de vidrio esmerilado en el segmento apical del lóbulo superior derecho y en el lóbulo medio. No se observan focos de condensación ni masas pulmonares. Tres nódulos en el lóbulo superior izquierdo, el mayor de 6 mm de diámetro. No se observan bronquiectasias. No se observa derrame pleural ni pericárdico.
Impresión: Tenues áreas de vidrio esmerilado en lóbulo superior y medio derechos que dado los antecedentes pueden corresponder a sangre en el espacio alveolar. Nódulos en lóbulo superior izquierdo de naturaleza indeterminada. Se sugiere controlar.